TC DE TÓRAX
HALLAZGOS: Árbol traqueo bronquial principal permeable. Nódulos presentes en tomografía previa de similar tamaño, el mayor alargado sólido de 11 mm adosado a la cisura, en relación a segmento anterior de lóbulo superior derecho Nódulos pulmonares calcificados menores a 3 mm, benignos. No han aparecido nuevos nódulos. No se observa derrame pleural ni neumotórax. Corazón de tamaño normal. Pericardio sin alteraciones. Grandes vasos de calibre y trayecto conservados. Aorta con algunas calcificaciones parietales. Pequeños linfonodos mediastínicos, algunos con calcificaciones. Cambios degenerativos en la columna dorsal asociado a osteofitos en su pared anterior. No se observan lesiones óseas traumáticas ni destructivas.
IMPRESIÓN DIAGNÓSTICA: Nódulos pulmonares de naturaleza indeterminada, sin cambios respecto a estudio previo.